Informe de TC de tórax
Hallazgos: Árbol traqueo-bronquial principal permeable. Los nódulos pulmonares descritos en el examen previo se mantienen en número y permanecen de igual tamaño que en estudio previo, sin encontrarse nódulos nuevos. El de mayor tamaño es de 3 mm (imagen 235) localizándose en segmento basal anteromedial del lóbulo inferior izquierdo. No se observa focos de condensación, derrame pleural ni neumotórax. Corazón de tamaño normal. Sin derrame pericárdico. Vasos mediastínicos permeables. Arteria subclavia derecha aberrante, como variante anatómica. No se observa linfonodos mediastínicos aumentados de tamaño. Esqueleto torácico sin lesiones óseas traumáticas ni infiltrativas.
Impresión: Pequeños nódulos pulmonares bilaterales en control, sin cambios.